TC DE TÓRAX

DESCRIPCIÓN DE HALLAZGOS:
Árbol tráqueo-bronquial principal permeable. Grandes vasos mediastínicos de trayecto y calibre normal. Bandas atelectásicas bilaterales. Nódulo de 2mm en el segmento ápico-posterior del lóbulo superior izquierdo (LSI) y otro en el segmento apical del LSD. No se observan focos de condensación. Leve disminución de volumen en el lóbulo medio. Bandas lineales residuales o atelectásicas bilaterales No se observa derrame pleural. No se observa linfonodos mediastínicos aumentados de tamaño. Corazón de tamaño normal. Aorta con calcificaciones parietales.

IMPRESIÓN DIAGNÓSTICA:
Pequeños nódulos pulmonares de aspecto indeterminado.